Antecedentes:
Insuficiencia respiratoria. EPOC. Se cuenta con tomografía del 10 de febrero para comparar.

Hallazgos:
Secreciones traqueobronquiales. Han disminuido en extensión los focos de condensación pulmonar bilaterales al comparar con estudio anterior. No se ha agregado otros focos. También ha disminuido el vidrio esmerilado del lóbulo superior izquierdo. El derrame pleural bilateral persiste de similar cuantía, simétrico, sin signos de tabicación, con densidad en rango líquido. No observo evidentes engrosamientos pleurales. Atelectasia pulmonar adyacente. Enfisema pulmonar sin cambios. Corazón y grandes vasos sin variaciones. No se observan adenopatías mediastínicas o hiliares evidentes.